Hallazgos:
Examen limitado por artefacto de movimiento respiratorio. Tubo endotraqueal a 32 mm de la carina. Catéter venoso yugular derecho con su extremo distal en vena cava superior. Línea venosa yugular izquierda con su extremo distal insinuada en vena cava superior. Sonda enteral avanzada hacia abdomen. Resto del árbol tráqueo-bronquial permeable con algunas secreciones en su lumen. Bandas atelectásicas subsegmentarias en lóbulo medio y língula . Consolidación con disminución de volumen, con bronquios permeables, de los segmentos basales de ambos lóbulos inferiores mayor a izquierda. Derrame pleural de leve cuantía bilateral. Corazón aumentado de tamaño con crecimiento de cámaras derechas. Calcificaciones aorto-coronarias. Pericardio sin alteraciones. No se observan linfonodos mediastínicos aumentados de tamaño. Múltiples fracturas costales izquierdas consolidadas. Signos de daño hepático crónico asociado a hipertensión portal caracterizado por ascitis y esplenomegalia. Sonda enteral avanzada a abdomen.

Impresión:
Condensación atelectásica de ambos lóbulos inferiores. Leve derrame bilateral. Cardiomegalia , signos de hipertensión pulmonar. Ateromatosis cálcica aortocoronaria. Signos de daño hepático crónico asociado a hipertensión portal.